Tomografía computada de tórax
Hallazgos: Árbol traqueo-bronquial principal permeable. Pulmones adecuadamente insuflados, sin imágenes de condensación ni nódulos sospechosos. Leves cambios cicatriciales apicales bilaterales. Superficies pleurales y pericardio sin alteraciones. Corazón de tamaño normal. Grandes vasos mediastínicos de trayecto y calibre normales. Mínima ateromatosis calcificada en la aorta descendente. No se observan linfonodos mediastínicos aumentados de tamaño. Linfonodo paracardíaco de 5 mm. Esqueleto torácico sin lesiones traumáticas ni infiltrativas evidentes.
Impresión diagnóstica: Sin hallazgos sugerentes de diseminación de su enfermedad en el tórax. Mínima ateromatosis calcificada en la aorta descendente.